TC de tórax
Hallazgos: Árbol traqueo-bronquial principal permeable. Pulmones adecuadamente insuflados, sin imágenes de condensación ni nódulos sospechosos. Bandas fibrosas pleuroparenquimatosas en lóbulos superiores, sin cambios. pequeños quistes aislados en ambos campos. leve dilatación de bronquios centrales, en especial segmento anterior del lóbulo superior derecho y lóbulo medio. No hay derrame pleural, pericardio sin alteraciones. Corazón de tamaño normal. Grandes vasos mediastínicos de trayecto y calibre normales. No se observan linfonodos mediastínicos aumentados de tamaño. Nódulo hipodenso tiroideo izquierdo de mismo tamaño que en examen previo. Esqueleto torácico sin lesiones traumáticas ni infiltrativas evidentes. Pectus excavatum. Reservorio de quimioterapia en región de pectoral mayor derecha con extremo distal en vena cava superior.
Impresión: Examen sin evidencia de diseminación torácica. Proceso fibroso pleuropulmonar según lo descrito, morfológicamente estable y con características de fibroelastosis. Nódulo tiroideo izquierdo, sin cambios.